TC de tórax

Hallazgos:
Tráquea permeable, con imágenes hipodensas en su lumen, así como en los bronquios fuentes y ocupación de gran parte del lumen del bronquio lobar inferior derecho y bronquios segmentarios. Engrosamiento de las paredes de la vía aérea bilateral. Moderado enfisema pulmonar centrolobulillar y paraseptal bilateral. Opacidad nodular focal pulmonar de aproximadamente 16 mm en el segmento posterior del lóbulo superior derecho. Banda atelectásica basal derecha. No se observa derrame pleural. Grandes vasos mediastínicos de trayecto normal. Ateromatosis cálcica aórtica y de troncos supraaórticos, con compromiso de aproximadamente un 50% del calibre del lumen de la arteria subclavia izquierda. Corazón de tamaño normal. Calcificaciones en arterias coronarias. Linfonodos supraclaviculares izquierdos y subcarinales de hasta 11 mm y retrocrurales de hasta 8 mm. Tiroides aumentada de tamaño, con imágenes hipodensas de hasta 13 mm en lóbulo izquierdo y calcificaciones.

Impresión:
Opacidad nodular focal en el lóbulo superior derecho de naturaleza indeterminada, pudiera ser de origen inflamatorio. Se sugiere controlar. Signos de obstrucción bronquial lobar inferior derecha, posiblemente por secreciones. Enfisema pulmonar. Ateromatosis cálcica aórtica, coronaria y de troncos supraaórticos, con mayor compromiso subclavio izquierdo. Linfonodos supraclaviculares izquierdos y mediastínicos levemente aumentados de tamaño. Bocio nodular.